TOMOGRAFÍA COMPUTADA DE TÓRAX
DESCRIPCIÓN DE HALLAZGOS: Arbol tráqueo bronquial principal permeable. Grandes vasos mediastínicos de calibre y trayecto normal. Arco aórtico con calcificaciones parietales. Pulmones bien insuflados sin imágenes de condensación. Nódulos pulmonares calcificados sin cambios respecto a examen previo. Pequeña opacidad apical de lóbulo superior derecho sin cambios respecto a examen previo. Linfonodo mediastínico de tamaño normal. No se observa derrame pleural ni neumotórax. Corazón de tamaño normal. No se observa derrame pericárdico. Nódulos tiroídeos.
IMPRESIÓN DIAGNÓSTICA: Nódulos pulmonares con características de benignidad.